Tomografía computada de tórax

Descripción de hallazgos:
Signos de neumonectomía izquierda. Arteria pulmonar aumentada de calibre, mide 35 mm. No se observa trombos en sus ramas. Aorta torácica de calibre normal, permeable, con placas de ateroma parcialmente calcificadas parietales. Corazón con discreta dilatación del VD, no se observa derrame pericárdico. Calcificaciones en arterias coronarias y en el anillo mitral. Linfonodos mediastínicos normales. Líquido laminar residual pleural izquierdo. Vía aérea principal permeable. No se observa focos de condensación ni nódulos de carácter sospechoso. Leve enfisema pulmonar paraseptal. Sin lesiones óseas de carácter agresivo. Nódulos tiroideos bilaterales hipodensos. Calcificación puntiforme hepática derecha en el segmento VI.